TC de tórax

Hallazgos:
Árbol traqueobronquial principal permeable. Leve enfisema paraseptal en lóbulos superiores. Dos nódulos sólidos de hasta 3 mm en el segmento basal anteromedial del LII (imágenes 204 y 239), sin variaciones significativas. No se observan nuevos nódulos sospechosos ni focos de condensación. Superficies pleurales y pericardio sin alteraciones. Grandes vasos mediastínicos de calibre y trayecto conservados. Corazón de tamaño normal. No se observan linfonodos mayores a 10 mm. Esqueleto torácico sin lesiones de aspecto infiltrativo.

Impresión:
Pequeños nódulos pulmonares izquierdos conocidos, sin variaciones. Resto sin cambios.